TC de tórax

Hallazgos:
Árbol traqueo-bronquial permeable. Impactaciones mucosas en vía aérea periférica y en la pared de la tráquea. No se observa imágenes de condensación. Dos nódulos sólidos de 3 mm en el segmento basal anteromedial del LII (imagen 196 y 236 respectivamente), sin cambios. Mínimo enfisema pulmonar paraseptal. Superficie pleural y pericardio sin alteraciones. Grandes vasos de trayecto y calibre normal. Arteria pulmonar de calibre normal. Linfonodos mediastínicos de tamaño menor a 10 mm. Corazón de tamaño normal. No se observa lesiones óseas destructivas. Cambios degenerativos interapofisiarios dorsales bajos.

Impresión:
Pequeños nódulos pulmonares izquierdos, sin cambios. Mínimo enfisema pulmonar.